TC de tórax
Hallazgos: Árbol tráqueo-bronquial principal permeable. Grandes vasos mediastínicos de trayecto y calibre normal. Tronco de la arteria pulmonar de 30 mm de calibre. Pulmones bien insuflados. Foco de condensación lobar con áreas de vidrio esmerilado en el lóbulo inferior derecho en toda su extensión, con predominio de los segmentos basales No se observa derrame pleural. No se observa linfonodos aumentados de tamaño. Corazón de tamaño normal. Leve derrame pericardico.
Impresión: Neumonia lobar inferior derecha.